TC de tórax

Hallazgos:
Tráquea y bronquios principales permeables. Han desaparecido las opacidades en vidrio esmerilado descritas en examen previo, persistiendo solo una pequeña imagen en el lóbulo medio del pulmón derecho. Nódulo subpleural derecho sin variaciones. Pequeño nódulo de 3 mm. en el lóbulo superior derecho, de aspecto indeterminado. Arteria pulmonar de calibre en límites normales. Se observa un defecto de llene en una rama subsegmentaria basal lateral izquierda, compatible con tromboembolismo pulmonar. No se observan otras alteraciones parenquimatosas. Corazón de tamaño normal con relación de VD/V1 es menor de 1 No observo adenopatías mediastínicas.

Impresión:
Tromboembolismo pulmonar subsegmentario basal lateral izquierdo. Han regresado las opacidades pulmonares visibles en examen previo. Pequeños nódulos derechos de carácter indeterminado.